ANTECEDENTES CLINICOS: Ca ovario en QMT. Se dispone de examen previo de abril del 2016 para comparar. Árbol tráqueo-bronquial principal permeable. Resto de nódulos sin aumento de tamaño significativo, respecto a examen previo. Pequeñas imágenes de impactación mucosa bronquial. No se observan focos de condensación. Tenue enfisema pulmonar. Superficies pleurales y pericardio sin alteraciones. Corazón de tamaño normal. Vía venosa yugular derecha con extremo distal en vena cava superior. Grandes vasos mediastínicos de calibre y trayecto conservados. No se observa linfonodos hiliares ni mediastínicos mayores a 10 mm. Espondilosis dorsal multisegmentaria. Tiroides de parénquima heterogéneo, sin cambios respecto a examen previo.
Impresión: Pequeños nódulos pulmonares, sin cambios. Leve enfisema pulmonar.